TC de tórax

Hallazgos:
Árbol traqueo-bronquial principal permeable. Bronquiectasias cilíndricas en lóbulo medio y lóbulos inferiores. No se observa focos de condensación. Persisten nódulos sólidos bilaterales de similar tamaño, el mayor de ellos de 12 mm en el segmento basal posterior del lóbulo inferior derecho, sin cambios. No han aparecido nuevos nódulos. Superficie pleural y pericárdica sin alteraciones. Corazón de tamaño normal. Grandes vasos mediastínicos de calibre normales. Mínima ateromatosis aórtica calcificada. No se observan linfonodos mayores 10 mm. En el esqueleto axial no se observa lesiones traumáticas ni destructivas. Espondilosis dorsal. En cortes superiores del abdomen se observan múltiples quistes hepáticos, vistos en exámenes previos y disminución difusa de la densidad hepática, compatible con esteatosis.

Impresión:
Control de nódulos pulmonares, sin cambios respecto a estudios previos. Bronquiectasias bilaterales, sin cambios.